Hallazgos:
Vía aérea principal permeable. Persisten las atelectasias crónicas en banda en el segmento apicoposterior de lóbulo superior izquierdo y superior del lóbulo inferior derecho. No han aparecido focos de condensación ni nódulos, tampoco derrame pleural. Corazón y vasos del mediastino sin cambios. Leve dilatación de arterias bronquiales. Pequeño nódulo mamario derecho de 12 mm. Sin lesiones óseas de carácter agresivo. Bocio difuso leve.

Impresión diagnóstica:
Sin evidencia de diseminación torácica.